Tomografía computada de tórax
Hallazgos: Aorta torácica de calibre y trayecto conservados en todos sus segmentos. Placas de ateroma parcialmente calcificadas en el arco aórtico Tronco de la arteria pulmonar mide 22 mm de diámetro. Corazón de tamaño normal. No se observa derrame pleural ni pericárdico Árbol traqueo-bronquial principal permeable. Linfonodos mediastínicos de tamaño normal. Atelectasias subsegmentarias bibasales. No se observa imágenes de condensación ni nódulos mayores 5 mm Esqueleto torácico sin lesiones.
Impresión diagnóstica: Ateromatosis aórtica.